TC de tórax
Hallazgos: Árbol traqueobronquial principal permeable. No se observa imágenes de condensación ni nódulos sospechosos. Atelectasias en el aspecto posterior de los segmentos basales de ambos lóbulos inferiores. Superficies pleural y pericárdica sin alteraciones. Corazón de tamaño normal. Grandes vasos mediastínicos de calibre y trayecto conservados. No se observan linfonodos mediastínicos aumentados de tamaño. Esqueleto torácico sin lesiones. Nódulo tiroideo en el lóbulo derecho hipodenso de aproximadamente 12 mm.
Impresión: Atelectasias bibasales. Nódulo tiroideo derecho.